Hallazgos: Árbol traqueo bronquial principal permeable. No se observan focos de condensación. Nódulos pulmonares bilaterales, sin cambios con respecto a tomografía previa. El mayor de ellos de 8 mm. No se observan linfonodos mediastínicos aumentados de tamaño. Corazón de tamaño conservado. Grandes vasos mediastínicos permeables, de calibre conservado. Se observa calcificación parietal de aorta torácica. Esófago distendido, con contenido líquido.
Impresión: Nódulos pulmonares bilaterales de aspecto radiológico indeterminado, sin cambios.